INFORME DE TC DE TÓRAX
DESCRIPCIÓN DE HALLAZGOS: Pulmones bien insuflados, sin sombras de condensación. Atelectasias subsegmentarias basales bilaterales. Árbol tráqueo-bronquial principal permeable. Grandes vasos mediastínicos de calibre normal. Aorta elongada de trayecto tortuoso, con ateromatosis calcificada en todo su trayecto y en sus ramas principales. No se observa linfonodos mediastínicos ni hiliares aumentados de tamaño. Corazón de tamaño normal, con ateromatosis coronaria. Cifoescoliosis dorsal marcada, asociada a espondilosis dorsal. Incidentalmente, se identifican quiste renal derecho y probable quiste renal izquierdo, no caracterizables por este método de estudio.
IMPRESIÓN DIAGNÓSTICA: Examen sin evidencias de enfermedad pulmonar difusa. Ateromatosis de aorta y sus ramas principales. Ateromatosis coronaria. Cifoescoliosis dorsal marcada. Quiste renal derecho y posible quiste renal izquierdo.